TC de tórax

Descripción de hallazgos:
Tráquea y bronquios principales permeables. Compromiso pulmonar difuso caracterizado por zona de atenuación en vidrio esmerilado y retículo fino, asociados a bronquiectasias y bronquiolectasias por tracción y patrón en mosaico . El compromiso tiene gradiente apico- basal . No se observa panalización. No se identifica focos de condensación ni nódulos. Grandes vasos mediastínicos de calibre y trayecto conservado. Corazón de tamaño normal. Calcificaciones en arterias coronaria. No se observa linfonodos mediastínicos aumentados de tamaño. Esqueleto torácico sin lesiones traumáticas ni infiltrativas. Pequeña hernia hiatal Clips quirúrgicos en lecho vesicular.

Impresión:
Enfermedad pulmonar difusa fibrosante con patrón inconsistente con UIP. Sus características son compatibles con neumonitis por hipersensibilidad.